TOMOGRAFÍA COMPUTADA DE TÓRAX
ANTECEDENTES: Insuficiencia cardíaca. Derrame pleural, neumonía.
DESCRIPCIÓN DE HALLAZGOS: Examen limitado por adquisición en espiración. Tráquea y ambos bronquios principales son permeables. Los pulmones están poco insuflados, presentando densidad heterogénea, lo que probablemente guarda relación con adquisición en espiración. Derrame pleural derecho de leve cuantía e izquierdo laminar. Atelectasia pasiva parcial de ambos lóbulos inferiores. Corazón aumentado de tamaño, resincronizador en pared torácica superior izquierda con electrodos en aurícula y VD, y vena interventricular anterior. Moderada calcificación aórtica y coronaria. Arteria pulmonar dilatada, alcanzando 34 mm. Derrame pericárdico de leve cuantía. Las imágenes de abdomen superior muestran ascitis severa, algunos signos de daño hepático crónico y disminución de tamaño renal bilateral.
IMPRESIÓN: Ascitis severa, derrame pleural leve a moderado. Atelectasia parcial de lóbulos inferiores. Cardiomegalia, signos de hipertensión pulmonar. Signos de daño renal crónico, algunos indicios de daño hepático crónico.